INFORME DE TC DE TÓRAX
HALLAZGOS: Árbol traqueo bronquial principal permeable. Engrosamiento difuso de paredes bronquiales. Algunas secreciones en bronquio derecho. Han desaparecido las opacidades de vidrio esmerilado del lóbulo inferior derecho visualizadas en examen previo. Pequeña área focal reticular asociada a bronquielectasias por tracción y vidrio esmerilado en segmento anterior de lóbulo superior izquierdo. No se observa imágenes de condensación. Pequeños nódulos calcificados y nódulo paracisural poligonal en el borde posterior de segmento lateral del lóbulo medio, benignos, sin cambios significativos Nódulos segmento posterior del lóbulo superior derecho, sin cambios. Ha aparecido nódulo pulmonar sólido de 4 mm en segmento superior de lóbulo inferior izquierdo (Imagen 129), otro nódulo de aspecto solido, contornos regulares, de 3 mm en segmento superior de lóbulo inferior derecho (Imagen 122) una ni otra pequeña opacidad de 3 mm peribronquiolar en vidrio esmerilado en el segmento apical del lóbulo superior derecho (66) de una imagen nodular dentro de un enfisema de en el mismo segmento de 5 mm (70). Enfisema centrolobulillar moderado y paraseptal substancial de predominio en lóbulos superiores, sin cambios. Superficies pleurales y pericárdica sin alteraciones. Corazón de tamaño normal. Grandes vasos mediastínicos de trayecto conservado. Ateromatosis aórtica calcificada. Linfonodos hiliares y mediastínicos de tamaño normal. Esqueleto torácico sin lesiones traumáticas ni destructivas. Espondilosis dorsal. Pequeñas lesiones focales hepáticas hipodensas y en el riñón izquierdo con aspecto quístico, sin cambios.
IMPRESIÓN DIAGNÓSTICA: Pequeños nódulos pulmonares de aparición reciente, de aspecto indeterminado. Resolución del foco de vidrio esmerilado del lóbulo inferior derecho. Enfisema pulmonar. Ateromatosis aórtica.